INFORME DE TC DE TÓRAX
HALLAZGOS: Examen técnicamente adecuado, con buena opacificación de la arteria pulmonar y sus ramas. No se observan defectos de llene en el árbol arterial pulmonar compatibles con trombos. Tronco de la arteria pulmonar de 31 mm de diámetro. Cardiomegalia con relación VD/VI < 1. Pericardio sin alteraciones. Calcificaciones coronarias. Grandes vasos mediastínicos de trayecto y calibre conservados. Ateromatosis calcificada aórtica y de vasos supraaórticos. No se observan linfonodos mediastínicos aumentados de tamaño. Moderado derrame pleural bilateral, atelectasias subsegmentarias pasivas. Árbol traqueo-bronquial principal permeable. Pulmones sin imágenes de condensación. Granulomas calcificados en ambos ápices de hasta 10 mm a derecha. Signos de congestión pulmonar caracterizados por leve engrosamiento del intersticio axial y tenues áreas de vidrio esmerilado difuso. Cambios degenerativos a la columna dorsal multisegmentarios. No se identifican lesiones traumáticas.
IMPRESIÓN DIAGNÓSTICA: Examen sin evidencias de tromboembolismo pulmonar. Signos de congestión pulmonar. Moderado derrame pleural bilateral. Cardiomegalia. Signos de hipertensión pulmonar. Ateromatosis calcificada aórtica y coronaria.